TC DE TÓRAX

DESCRIPCIÓN DE HALLAZGOS:
Examen técnicamente adecuado, con buena opacificación de la arteria pulmonar y sus ramas. No se observan defectos de llene en el árbol arterial pulmonar compatibles con trombos. Tronco de la arteria pulmonar de 27 mm de diámetro. Cámaras cardiacas de tamaño conservado, con relación VD/VI < 1. Grandes vasos mediastínicos sin alteraciones. No se observan linfonodos mediastínicos aumentados de tamaño. Superficies pleurales y pericardio persisten sin alteraciones. Árbol traqueo-bronquial principal permeable. Significativo aumento de tamaño de las áreas en vidrio esmerilado evaluables, de compromiso de los lóbulos inferiores. Han aumentado de tamaño y número de las pequeños focos de condensación en segmentos basales posteriores. Mantienen sin cambios el enfisema centrolobulillar y los quistes enfisematosos de lóbulo superior izquierdo. Similar engrosamiento pleural apical izquierdo. Esqueleto torácico sin lesiones agresivas.

IMPRESIÓN:
Examen sin evidencias de tromboembolismo pulmonar. Aumento de extensión de las áreas en vidrio esmerilado con compromiso panlobular, secundario a neumonía por covid. El resto del estudio sin variaciones significativas.